Descripción de hallazgos: Árbol traqueo-bronquial principal permeable. Pulmones adecuadamente insuflados, sin imágenes de condensación. Nódulo sólido de 10 mm en el segmento superior del lóbulo inferior izquierdo. Existe otro nódulo de configuración poligonal en el segmento anterior del lóbulo superior derecho, de hasta 7 mm, de naturaleza indeterminada Superficies pleurales y pericardio sin alteraciones. Corazón de tamaño normal. Grandes vasos mediastínicos de trayecto y calibre normales. No se observan linfonodos mediastínicos aumentados de tamaño. Engrosamiento parietal circunferencial e irregular segmentario del esófago distal, de aspecto neoplásico, con una extensión craneocaudal de aproximadamente 51 mm que aparentemente compromete la unión esófago-gástrica. Se observa aumento de la densidad del tejido adiposo periesofagico, asociado a pequeñas adenopatías adyacentes, de hasta 10 mm de diámetro mayor. Esqueleto torácico sin lesiones.
Impresión: Engrosamiento parietal del esófago distal, con compromiso de la unión esófago-gástrica, de aspecto neoplásico según lo descrito. Nódulo pulmonar izquierdo sugerente de implante secundario.